Informe de TC de tórax

Descripción de hallazgos:
Árbol traqueo-bronquial principal permeable. Pulmones sin imágenes de condensación. Nódulo de 3 mm en el lóbulo inferior derecho (imagen 270) Leve enfisema paraseptal en los lóbulos inferiores. Superficies pleurales sin alteraciones. Corazón de tamaño normal. Leve derrame pericárdico. Grandes vasos mediastínicos de trayecto y calibre normales. En el mediastino anterior se aprecia una masa de partes blandas ovalada de 9,1 x 7,2 cm, con áreas de menor atenuación, sin calcificaciones, que realza tras el uso de contraste, redondeada, de bordes bien definidos, que contacta y desplaza la aorta ascendente, al corazón y al pulmón derecho, sin evidentes signos de infiltración. También contacta la pared torácica anterior sin infiltrarla. No se observa linfonodos mediastínicos aumentados de tamaño. Esqueleto torácico sin lesiones traumáticas ni infiltrativas evidentes. Bocio tiroideo leve.

Impresión diagnóstica:
Masa mediastínica anterior que puede corresponder a un timoma. Leve enfisema pulmonar.